TC de tórax

Hallazgos:
Árbol tráqueo-bronquial principal permeable. Grandes vasos mediastínicos de trayecto y calibre normal. Pulmones bien insuflados, sin sombras de condensación. Nódulo de 4 mm en segmento anterior de lóbulo superior derecho y otro de 2 mm. Enfisema paraseptal leve de ambos lóbulos superiores. No se observa derrame pleural. No se observa linfonodos mediastínicos aumentados de tamaño. Corazón de tamaño normal.

Impresión:
Pequeños nódulos pulmonares de naturaleza indeterminada. Enfisema leve.